Informe de TC de tórax
Hallazgos: Traquea y vía aérea principal permeables. Se comparan los siguientes nódulos: SEGMENTO 31/01/2012 (mm) 03/11/2011 30/08/2011 Apico-posterior del LSI 9 8 8 Língula 16 14 13 Posterior del LII 15 14 13 Posterior del LID 13 10 7 Superior del LID 22 18 17 El resto de los nodulos impresionan haber aumentado de tamaño respecto a examen previos. No se identifican claros focos de condensación, ni derrame pleural ni neumotórax. Corazón de tamaño normal. Grandes vasos mediastínicos de configuración normal, con algunas placas ateromatosas calcificadas. No se identifican linfonodos mediastínicos aumentados de tamaño.
Impresión diagnóstica: Control de nódulos pulmonares compatibles con implantes secundarios que han aumentado de tamaño con respecto a exámenes previos.